Descripción de hallazgos:
Aorta torácica permeable. Válvula aórtica tricúspide. Arco aórtico a derecha. Vasos supraaórticos permeables en su origen, emergen del arco en el siguiente orden de derecha a izquierda: arteria subclavia derecha, AC común derecha, AC común izquierda, con la AC común derecha en posición anterior. Arteria subclavia izquierda aberrante, de curso retroesofágico y trayecto de caudal al craneal, en su origen se encuentra aumentada de calibre, mide 20 x 20 mm, lo que determina compresión del tercio medio del esófago, que presenta dilatación proximal. La aorta descendente proximal, inmediatamente distal a la emergencia de la arteria subclavia izquierda se encuentra algo dilatada, mide 30 x 29 mm. Medidas de la aorta: Segmento Medida (mm) Anillo valvular aórtico 26 x 20 Porción sinusal 30 x 28 x 27 Unión sino-tubular 29 x 26 Aorta ascendente proximal 28 x 28 Aorta ascendente distal 27 x 25 Arco aórtico transverso 26 x 24 Arco aórtico distal 24 x 17 Aorta descendente distal 26 x 23 Aorta infradiafragmática 21 x 19 Aorta a la altura del tronco celíaco 20 x 19 Aorta a la altura de la arteria mesentérica superior 18 x 17 Aorta a la altura de las arterias renales 14 x 14 Aorta infrarrenal 14 x 13 Tronco de la arteria pulmonar de 20 mm de diámetro. Corazón de tamaño normal. El origen de las arterias coronarias es normal. Linfonodos mediastínicos de tamaño normal. Superficies pleurales y pericardio sin alteraciones. Árbol traqueo-bronquial principal permeable. Pulmones adecuadamente insuflados, sin imágenes de condensación ni nódulos. Esqueleto torácico sin lesiones. En el hígado se observa dos lesiones con realce en fase arterial, que se homogenizan con el parénquima en la fase portal, ubicadas en los segmentos VIII y V, la mayor de aproximadamente 20 mm. Focos de adelgazamiento de parénquima renal bilaterales de aspecto cicatricial y pequeños quistes corticales de aspecto simple. Leve engrosamiento y realce de las paredes de los uréteres, algo mayor a izquierda.

Impresión diagnóstica:
Arco aórtico derecho. Arteria subclavia izquierda aberrante con divertículo retroesofágico (equivalente a divertículo de Kommerell) y compresión esofágica secundaria. Lesiones focales hepáticas que pudieran corresponder a hiperplasia nodular focal. Cicatrices renales bilaterales. Leve engrosamiento urotelial bilateral que puede ser de origen inflamatorio.